Hallazgos:
Examen técnicamente adecuado, con buena opacificación de la arteria pulmonar y sus ramas. No se observan defectos de llene en el árbol arterial pulmonar compatibles con trombos. Tronco de la arteria pulmonar de 21 mm de diámetro. Cámaras cardiacas de tamaño conservado, con relación VD/VI < 1. Electrodos de DAI posicionados en pared del VD. Grandes vasos mediastínicos sin alteraciones. No se observan linfonodos mediastínicos aumentados de tamaño. Clips quirúrgicos mediastínicos superiores. Superficies pleurales y pericardio sin alteraciones. Árbol traqueo-bronquial principal permeable. Pulmones adecuadamente insuflados, sin imágenes de condensación ni nódulos. Finas bandas atelectásicas subsegmentarias basales derechas. Esqueleto torácico sin lesiones traumáticas ni infiltrativas evidentes. Cambios posquirúrgicos de esternotomía, con suturas metálicas continuas.

Impresión:
Examen sin evidencias de tromboembolismo pulmonar. Finas bandas atelectásicas subsegmentarias basales derechas. Cambios posquirúrgicos de esternotomía.